Descripción de hallazgos: Ha aumentado el derrame pleural bilateral, siendo moderado, con densidad de agua y sin signos de lobulación. Atelectasia completa de los lóbulos inferiores. No se observa neumotórax. Corazón y vasos mediastínicos sin cambios. No se observa derrame pericárdico. No se observaron adenopatías. Aumento de tamaño de los focos de condensación de los segmentos posteriores de los lóbulos superiores. El compromiso pulmonar nodular sin variaciones significativas. Tubo traqueal bien posicionado. Se instalado catéter epicutáneo derecho, con extremo distal en vena cava superior. Resto sin variaciones significativas.